Informe de TC de tórax

Antecedentes clínicos:
Sospecha de trombosis mesentérica, accidente cerebrovascular isquémico, tromboembolismo pulmonar segmentario, TVP izquierda, enfermedad arterial oclusiva. Fibrilación auricular. Se compara con examen reciente del 5 de noviembre.

Hallazgos:
Adecuado contraste de la arteria pulmonar y sus ramas. Has disminuido de tamaño los defectos de llene centrales de las ramas para el segmento medial del lóbulo medio y para el segmento apical del lóbulo superior derecho. Dilatación del tronco arteria pulmonar, mide 35 mm. Las ramas de la arteria pulmonar son tortuosas y sufrenamputación brusca en el nivel segmentario. Aorta torácica permeable, sin flap de disección ni hematoma intramural. Presenta extensas placas de ateroma parcialmente calcificadas parietales, algunas de superficie ulcerada en la aorta descendente. También hay placas calcificadas en los troncos supraaórticos. Corazón con aumento de tamaño de las aurículas. No se observa derrame pericárdico. Calcificaciones en arterias coronarias. Derrame pleural laminar izquierdo. No se observa adenopatías. Sonda enteral avanzada a estómago. Hernia hiatal por deslizamiento, con fondo gástrico ascendido del tórax. Nódulo tiroideo izquierdo hipodenso de 29 mm. Catéter central izquierdo con extremo distal en vena cava superior. Engrosamiento difuso de las paredes bronquiales acentuado, con abundantes secreciones en la tráquea y bronquio fuente derecho. Adquisición en espiración, que demuestra colapso casi completo de los bronquios fuentes en su tercio medio. Atelectasias bibasales. No se observa focos de condensación ni nódulos morfología sospechosa. Bandas parenquimatosas retráctiles y nódulos calcificados bilaterales, mayores en los lóbulos superiores, de aspecto secuelar. Enfisema paraseptal sustancial. Patrón de atenuación en mosaico pulmonar bilateral, con acentuada disminución de calibre de las estructuras vasculares en las áreas hipodensas, especialmente en el pulmón izquierdo. No se observan lesiones óseas infiltrativas. Secuelas de fracturas costales derechas.

Impresión diagnóstica:
Resolución parcial del tromboembolismo segmentario de aspecto agudo pulmonar derecho. Signos de hipertensión pulmonar. Dilatación biauricular. Ateromatosis aortocoronaria, con placas de aspecto vulnerable en aorta descendente. Nódulo tiroideo izquierdo. Hernia hiatal. Broncomalacia y signos de bronquiolitis constrictiva. Enfisema pulmonar.